Hallazgos: Examen técnicamente adecuado, con buena opacificación de la arteria pulmonar y sus ramas. No se observan defectos de llene en el árbol arterial pulmonar compatibles con trombos. Tronco de la arteria pulmonar de 23 mm de diámetro. Cámaras cardiacas de tamaño conservado, con relación VD/VI < 1. Grandes vasos mediastínicos sin alteraciones. No se observan linfonodos mediastínicos aumentados de tamaño. No se observa derrame pleural ni pericárdico. Árbol traqueo-bronquial principal permeable. Bronquios para los segmentos basales se encuentran obstruidos con contenido mucoso, más evidente a izquierda. Pulmones hipoinsuflados; en los segmentos superiores de ambos lóbulos inferiores y de menor cuantía en el segmento anterior del lóbulo superior izquierdo se identifican múltiples imágenes nodulares centrolobulillares, e imágenes de relleno alveolar tienden a confluir hacia el segmento basal izquierdo. No se observan nódulos mayores a 6 mm. Cambios degenerativos en columna dorsal.
Impresión diagnóstica: Examen negativo para TEP. Condensacion de ambos lobulos inferiores mayor a izquierda, con algunos sisgnos de bronquiolitis. Considerar etiologia infecciosa en diagnostico diferencial. Cambios degenerativos dorsales.